Hallazgos: Artefacto por movimiento hacia las bases pulmonares, lo que degrada la calidad de la imagen. Árbol traqueo-bronquial principal permeable. Múltiples nódulos sólidos parenquimatosos bilaterales de hasta 15 mm, de distribución al azar. Áreas de atenuación en mosaico de predominio basal derecho. Bronquiectasia cilíndrica en el segmento apical del lóbulo superior derecho. Atelectasia parcial del lóbulo inferior izquierdo. Superficies pleurales y pericardio sin alteraciones. Corazón de tamaño normal. Calcificaciones coronarias. Grandes vasos mediastínicos de calibre y trayecto normal, permeables. Leve ateromatosis cálcica aórtica. No se observan linfonodos mediastínicos aumentados de tamaño. En el espacio visceral cervical se identifica una masa de partes blandas heterogénea, mal definida, de 55 x 46 mm en el plano axial, que desvía la tráquea hacia anterior y hacia la izquierda, no logrando identificarse un plano de clivaje con ésta ni con el esófago proximal. Las arterias carótidas comunes se encuentran permeables, con disminución de su lumen, englobadas por la masa. La vena yugular interna izquierda se encuentra permeable, colapsada, sin lograr identificarse la vena yugular interna derecha. Adyacente a la masa se observan dos colecciones líquidas, la izquierda con algunas burbujas, de 33 x 14 mm. Linfonodos regionales aumentados de número y tamaño. Catéter venoso central con extremo distal ubicado en vena cava superior. Enfisema de partes blandas en la zona de inserción del catéter. Esqueleto torácico sin lesiones traumáticas ni infiltrativas evidentes.
Impresión: Masa cervical de aspecto neoplásico, asociado a colecciones líquidas adyacentes, adenopatías regionales y trombosis de la vena yugular derecha. Nódulos pulmonares bilaterales de aspecto secundario.